Antecedentes clínicos de derrame pleural bilateral. Peritonitis. Derivación ventrículo peritoneal. Hallazgos. Tráquea y bronquios de calibre normal, permeables. Leve derrame pleural bilateral. Atelectasia de los segmentos pulmonares basales posteriores de los lóbulos inferiores. No se identifica áreas de condensación ni nódulos de carácter sospechoso. Corazón de tamaño normal. Grandes vasos mediastínicos de calibre normal. No se identifica adenopatías mediastino. Glándula tiroides de densidad heterogénea. No se identifica lesiones óseas. Derivación ventrículo peritoneal ubicada en tejido celular subcutáneo anterior del hemitórax izquierdo.

Impresión diagnóstica:
Leve derrame pleural bilateral.